Descripción de hallazgos: Árbol traqueo-bronquial principal permeable. Tubo endotraqueal con extremo distal a 42 mm de la carina. Pulmones adecuadamente insuflados, sin imágenes de condensación ni nódulos sospechosos. Opacidades en vidrio esmerilado de distribución peribroncovascular en lóbulo superior izquierdo. Atelectasias subsegmentarias bibasales. Moderado derrame pleural bilateral. Pericardio sin alteraciones. Corazón aumentado de tamaño. Reemplazo valvular mitral. Grandes vasos mediastínicos de trayecto y calibre normales. No se observan linfonodos mediastínicos aumentados de tamaño. Esqueleto torácico sin lesiones traumáticas ni infiltrativas evidentes. Espondilosis dorsal. Sonda enteral con extremo distal en estomago. Suturas de esternotomia.
Impresión: Moderado derrame pleural bilateral. Opacidades en vidrio esmerilado en lóbulo superior izquierdo, inespecífica. Correlacionar con antecedentes clínicos.